Descripción de hallazgos:
Adecuado contraste de arteria pulmonar y ramas principales. No se observan defectos de llene sugerentes de trombos. Tronco de la arteria pulmonar de calibre normal. Corazón de tamaño conservado, con una relación VD-VI menor a 1. Leve derrame pericárdico. Aorta torácica de calibre conservado, con algunas placas de ateroma parietales parcialmente calcificadas. Masa sólida en el mediastino medio extendido en la región paratraqueal e hiliar derecha que corresponde a un conglomerado de adenopatías que determina disminución de calibre del bronquio fuente derecho y del bronquio lobar superior derecho, oclusión del bronquio para el segmento anterior, disminución de calibre de la vena cava superior, la que se encuentra permeable y oclusión de la rama arterial pulmonar para el lóbulo superior derecho. Se asocia a adenopatías mejor definidas supraclaviculares, para-aórticas y subaórticas Tráquea permeable. Algunos fenómenos de impactación mucosa de la vía aérea pequeña. Enfisema pulmonar centrolobulillar y paraseptal bilateral, mayor en los lóbulos superiores. Pequeños nódulos centrolobulillares en el LSD. Foco de condensación en la periferia del segmento posterior del lóbulo superior derecho se similares características que en estudio anterior. Pequeña opacidad en vidrio esmerilado peribroncovascular central en el lóbulo medio. Tenue patrón de atenuación en mosaico pulmonar bilateral, con menor densidad de estructuras vasculares en las áreas de parénquima hipodenso. Nódulo pulmonar de 4 mm en segmento medial del lóbulo medio. No se observa neumotórax. Mínimo derrame pleural derecho.

Impresión:
Examen sin evidencia de tromboembolismo pulmonar. Masa mediastínica y adenopatias mediastinicas-supraclaviculares de aspecto neoplásico, con compromiso de arteria y bronquio para el lóbulo superior derecho según lo descrito. Foco de condensación del lóbulo superior derecho. Leve derrame pericárdico y derrame pleural laminar derecho. Enfisema pulmonar. Pequeño nódulo pulmonar derecho de naturaleza indeterminada.